TC DE TÓRAX
HALLAZGOS: Árbol tráqueo-bronquial principal permeable. Neumotórax leve a izquierda, de distribucion anterior. Tubo pleural con extremo distal en base izquierda hacia posterior, no en relacion al neumotorax. Lesión pulmonar cavitada y con nivel hidroaereo, de aproximadamente 3 x 3 cm en segmento lingular superior marginada por área en vidrio esmerilado. No estaba presente en TC previa. Lesion quistica de 16 mm. en region central de la lingula, no evidente en estudio previo. Han disminuisdo significativamente los focos de opacidad en vidrio esmerilado de lóbulos superiores. Grandes vasos mediastínicos de trayecto y calibre normal. Derrame pleural moderado a derecha y leve a izquierda asociado a atelectasia pasiva de segmentos basales, sin cambios. Enfisema paraseptal de predominio en lóbulos superiores. No se observa linfonodos mediastínicos aumentados de tamaño. Corazón de tamaño normal. Extenso enfisema de partes blandas, mayor a izquierda. Tubo traqueal bien posicionado. Sonda enteral avanzada hasta abdomen.
IMPRESIÓN: Masa pulmonar cavitada que dado rápida aparición y características morfológicas probablemente corresponde a foco de contusión y hematoma. Parece menos probable un origen infeccioso de esta lesión. Neumatocele lingular. Neumotórax leve izquierdo, asociado a extenso enfisema subcutáneo. Enfisema pulmonar. Derrame pleural moderado a derecha y leve a izquierda.